TOMOGRAFÍA COMPUTADA DE TÓRAX
DESCRIPCIÓN DE HALLAZGOS: Arteria pulmonar y sus ramas lobares y segmentarias permeables, de calibre y trayecto conservados, sin imágenes intraluminales sugerentes de trombos. Aorta de trayecto y calibre normales Cavidades cardíacas de características habituales. No observo linfonodos mediastinicos aumentados de tamaño. Parénquima pulmonar de densidad conservada. No se observan focos de condensación Tráquea y bronquios principales permeables. Leve derrame pleural derecho con pequeñas atelectasias lineales basales ipsilaterales
IMPRESIÓN: Exámen sin signos actuales de TEP hasta ramas segmentarias. Leve derrame pleural derecho.